Descripción de hallazgos: Árbol traqueo-bronquial principal permeable. Masa pulmonar periférica localizada en el segmento basal lateral del lóbulo inferior izquierdo, de bordes irregulares e incluso espiculados, con un área cavitada y que muestra realce heterogéneo con el uso de contraste. Esta lesión mide aproximadamente 35 x 38 mm en sus diámetros axiales mayores por 40 mm en su eje cefalocaudal y contacta por más de 3 cm la superficie pleural lateral la cual se aprecia levemente engrosada. No se observan otras masas ni nódulos pulmonares sospechosos. Engrosamiento liso de los septos y de la cisura adyacentes a la lesión. Opacidades pleuroparenquimatosas biapicales, posiblemente cicatriciales. Moderado enfisema centrolobulillar bilateral y leve paraseptal, de predominio en lóbulos superiores. No se identifica derrame pleural ni neumotórax. Corazón de tamaño normal, sin derrame pericárdico. Grandes vasos mediastínicos de trayecto y calibre normales. Ateromatosis hipodensa parcialmente calcificada del arco aórtico y de aorta descendente. Múltiples adenopatías mediastínicas e hiliares bilaterales, algunas de ellas con centro hipodenso, las de mayor tamaño paraesofágicas y paraaórticas de hasta 25 mm. Adenopatías cervicales inferiores izquierdas, también algunas con centro hipodenso. Esqueleto torácico sin lesiones infiltrativas ni traumáticas evidentes.
Impresión: Masa en lóbulo inferior izquierdo con aspecto de neoplasia primaria pulmonar. Asocia múltiples adenopatías mediastínicas e hiliares bilaterales y cervicales izquierdas, de aspecto secundario. Engrosamiento septal liso y del plano cisural adyacente a la lesión neoplásica, que puede corresponder congestión linfática o linfangitis carcinomatosa. Moderado enfisema pulmonar. Ateromatosis aórtica.